Descripción de hallazgos: Vía aérea principal permeable. No se observa focos de condensación ni nódulos sospechosos. Pequeñas atelectasias subsegmentarias bibasales, y otras bilaterales secundarias a hipoventilación, sin significado patológico. No se observa derrame pleural. Corazón de tamaño normal, sin derrame pericárdico. Grandes vasos mediastínicos permeables, de calibre normal. No se identifican linfonodos mayores de 10 mm. Esqueleto torácico sin evidencia de lesiones traumáticas recientes ni infiltrativas.
Impresión: Examen sin hallazgos patológicos. En particular, no hay evidencia de lesión traumática reciente.